Hallazgos: Examen técnicamente adecuado, con buena opacificación de la arteria pulmonar y sus ramas. No se observan defectos de llene en el árbol arterial pulmonar compatibles con trombos. Tronco de la arteria pulmonar de 26 mm de diámetro. Retornos venosos sistémicos normales. Catéter venoso central subclavio izquierdo con extremo distal en unión cavo atrial. Cámaras cardiacas de tamaño conservado, con relación VD/VI < 1. Grandes vasos mediastínicos sin alteraciones. Árbol traqueo-bronquial principal permeable. Pulmones adecuadamente insuflados, sin imágenes de condensación ni nódulos. Superficies pleurales y pericardio sin alteraciones. No se observan linfonodos mediastínicos aumentados de tamaño. Leve aumento del tamaño tiroideo, con algunos nódulos hipodensos. Lesiones escleróticas de aspecto indeterminado en los cuerpos vertebrales de T6, L1 y L2.
Impresión: Examen sin evidencias de tromboembolismo pulmonar. Lesiones escleróticas en los cuerpos vertebrales de T6, L1 y L2 de reciente aparición que pueden ser secundarias. Bocio nodular.